INFORME DE TC DE TÓRAX

HALLAZGOS:
Tráquea y bronquios principales permeables. Pulmones poco insuflados, sin evidencias de edema intersticial. Pequeños focos periféricos de consolidación en lóbulos superiores. Condensación atelectásicas de lóbulos inferiores. Moderado derrame pleural bilateral. Corazón aumentado tamaño, signos de cirugia de vascularización. Catéter de hemodiálisis con extremo distal en tronco venoso izquierdo. Pequeños focos de consolidación en lóbulos superiores. Múltiples fracturas costales de arcos anteriores a derecha.

IMPRESIÓN DIAGNÓSTICA:
Moderado derrame pleural bilateral. Atelectasia pasiva de lóbulos inferiores.